Tomografía computada de tórax

ANTECEDENTES: Ca de colon operado octubre 2015. Seguimiento. Se dispone de tomografía de tórax previa el 17-06-2016 para comparar. HALLAZGOOS: Árbol tráqueo-bronquial principal permeable. Dilatación bronquiolar focal en el segmento apical del lóbulo superior derecho. Pulmones sin imágenes de condensación. No han aparecido nódulos pulmonares sospechosos. Grandes vasos mediastínicos de trayecto y calibre normal. No se observa derrame pleural ni derrame pericárdico. No se observa linfonodos mediastínicos aumentados de tamaño. Corazón de tamaño normal. Glándula tiroides aumentada de tamaño, con pequeños nódulos hipodensos bilaterales de hasta 8 mm. Esqueleto torácico sin lesiones de aspecto agresivo. Hernia diafragmática posterior derecha, con contenido adiposo.

Impresión:
Sin evidencias de diseminación secundaria. Bocio nodular.